TOMOGRAFÍA COMPUTADA DE TÓRAX
HALLAZGOS: Adecuado contraste arteria pulmonar y ramas principales. No se observan defectos sugerentes de trombos. El tronco de la arteria pulmonar mide 23 mm. Corazón aumentado de tamaño, con crecimiento de cavidades derechas y leve dilatación de la zona de desembocadura del seno coronario. Leve derrame pericárdico. Signos de cirugía de revascularización miocárdica. Aorta de calibre normal, con placas de ateroma calcificadas parietales. Linfonodos mediastínicos, hiliares derechos y retrocrurales levemente aumentados de tamaño. Traquea y bronquios principales permeables. Pequeños focos de relleno alveolar y algunas opacidades en vidrio esmerilado de distribución en parche periféricas bilaterales mayores a derecha, no visibles en TC previa de julio de 2013. Remisión casi completa del derrame pleural izquierdo (antecedente de cirugía), con reexpansión del lóbulo inferior. Algunas opacidades reticulares periféricas pulmonares bilaterales, asociadas a bronquiolectasias por tracción. No se observa derrame pleural a derecha. No se observa neumotórax. Esternotomía y alambre de cerclaje, con dehiscencia en la porción proximal de aproximadamente 8 mm. Aumento de volumen de los tejidos blandos adyacentes a la estereotomía y leve cantidad de líquido, sin colecciones delimitadas ni burbujas de gas. Solución de continuidad del plano cutáneo en la línea media de aproximadamente 31 x 15 mm.
IMPRESIÓN: Examen sin evidencias de tromboembolismo pulmonar. Pequeños focos de relleno alveolar pulmonar derechos de reciente aparición. Pequeño derrame pleural izquierdo residual Enfermedad pulmonar difusa con elementos de fibrosis, sin cambios. Cambios post quirúrgicos en mediastino anterior y signos de cirugía de revascularización miocárdica. Resto del estudio sin variaciones significativas.